DESCRIPCIÓN DE HALLAZGOS: Vía aérea principal permeable. Disminución significativa de tamaño y densidad de los numerosos focos de condensación y vidrio esmerilado bilaterales. Nódulo pulmonar sólido bilobulado de 22 mm (imagen 141), rodeado por escaso vidrio esmerilado en el segmento superior del lóbulo inferior izquierdo y otros dos en el segmento superior del lóbulo inferior derecho (imágenes 152 y 158), todos de menor tamaño. No han aparecido nuevos nódulos. Superficies pleurales y pericardio sin alteraciones. Corazón de tamaño normal. Grandes vasos mediastínicos de trayecto y calibre normales. No se observan linfonodos mediastínicos aumentados de tamaño. Linfonodo calcificado abdominal, adyacente a la vena cava inferior. Esqueleto torácico sin lesiones.
IMPRESIÓN DIAGNÓSTICA: Los hallazgos descritos son compatibles con el diagnóstico de referencia, con importante disminución de la actividad inflamatoria de su enfermedad de base. Nódulos pulmonares bilaterales de aspecto residual.